Descripción de hallazgos:
Árbol tráqueo-bronquial principal permeable. Aneurisma de aorta descendente con endoprótesis vascular desde la porción posterior del arco aórtico hasta nivel de T8, sin evidencias de complicación. La dilatación alcanza hasta hiato diafragmático. La zona de mayor dilatación mide 54 mm. La aorta ascendente mide 33 mm. Placa de ateroma en el origen de la subclavia izquierda con un trombo asociado. En el trayecto de la carótida izquierda se observa una opacidad de aspecto hemático y escasas burbujas de gas que se extiende a la región cervical superficial. Aneurisma de aorta abdominal hasta 51mm de diámetro con ateromatosis cálcica de pared a 40 mm de la emergencia de las arterias renales, se observa reborde irregular en región anterior. Tronco arteria pulmonar de 23mm. Pulmones hipoinsuflados, bandas atelectásicas bibasales, sin imágenes de condensación ni nódulos. Derrame pleural laminar bilateral. No se observa linfonodos mediastínicos aumentados de tamaño. Corazón de tamaño normal. Fracturas costales izquierdas consolidadas.

Impresión:
Aneurisma de aorta descendente tratada con endoprotesis. Hematoma cervical izquierdo y leve enfisema partes blandas. Derrame pleural laminar bilateral.